TC DE TÓRAX
HALLAZGOS: Árbol tráqueo bronquial principal permeable. Cánula de traqueostomía bien posicionada. En ambos campos pulmonares se observa opacidades atelectásicas que comprometen los segmentos basales de ambos lóbulos inferiores, sin observar foco de condensación propiamente tal. Hay mínimo derrame pleural a izquierda, sin realce de las hojas pleurales. En el mediastino no observo adenopatías. Aorta y arteria pulmonar mantienen calibre normal, leve calcificación del arco aórtico. Corazón de tamaño normal. No hay alteraciones pericárdicas. Por el esófago torácico pasa sonda enteral que tiene su extremo distal dirigido hacia el abdomen. Vía venosa central subclavia derecha con su extremo distal dirigido hacia la vena yugular derecha ipsilateral, hacia craneal.
IMPRESIÓN: Fenómenos atelectásicos en ambas bases pulmonares. La vía venosa central derecha tiene su extremo distal dirigido hacia cefálico por la vena yugular derecha. Mínimo derrame pleural izquierdo.